Hallazgos:
Árbol tráqueo-bronquial principal permeable. Grandes vasos mediastínicos de trayecto y calibre normal. Pulmones bien insuflados, sin sombras de condensación . Imágenes densas lineales paramediastinicas en el lobulo superior derecho, compatibles con secuelas de neumonitis actinica. Nodulo de 2 mm en el segmento posterior del lobulo superior derecho. Nodulo de 2 mm en el segmento lateral del lobulo medio adyacente a la cisura menor. Nodulo de 3 mm en el segmento lateral del lobulo medio. Nodulo de 4 mm en el segmento medial del lobulo medio Nodulo de 4 mm en el segmento basal posterior del lobulo inferior derecho. Nodulo alargado, de aproximadamente 6 mm en el segmento basal posterior del lobulo inferior izquierdo. No se observa derrame pleural. No se observa linfonodos mediastínicos aumentados de tamaño. Corazón de tamaño normal.

Impresión diagnóstica:
Pequeños nodulos pulmonares de naturaleza indeterminada. Secuelas de neumonitis actinica en el lobulo superior derecho.